TOMOGRAFÍA COMPUTADA DE TÓRAX

HALLAZGOS:
Artefacto por movimiento respiratorio. Vía aérea principal permeable, con algunas secreciones en bronquios fuentes. Traqueostomía sin cambios de posición. Han disminuido de densidad y extensión los focos de vidrio esmerilado del lóbulo inferior derecho, actualmente comprometen el segmento basal posterior y escasamente el segmento superior. No hay cambios significativos en los pequeños focos de relleno alveolar y en el compromiso inflamatorio en vía aérea del lóbulo inferior izquierdo. Derrame pleural izquierdo leve y laminar derecho, ambos de menor cuantía. Disminución de la cantidad de líquido pericárdico. Mínimo neumomediastino. Neumotórax laminar bilateral, menor que en examen previo. El resto del examen no muestra cambios relevantes que consignar.